TC de tórax
Hallazgos: Vía aérea principal permeable. No se observan focos de condensación. Nódulo del lóbulo superior izquierdo de 3 mm, sin cambios respecto a examen previo. No se observa neumotórax ni derrame pleural. Grandes vasos mediastínicos de calibre y trayecto conservados. Corazón de tamaño normal. Calcificaciones en las arterias coronarias, sin cambios. No se observan linfonodos mediastínicos ni hiliares mayores a 10 mm. Persiste sin cambios linfonodos supraclaviculares y axilares izquierdos.
Impresión diagnóstica: Nódulo pulmonar izquierdo, sin cambios. Ateromatosis coronaria.